TOMOGRAFÍA COMPUTADA DE TÓRAX

HALLAZGOS:
Árbol traqueo-bronquial principal permeable. Pulmones adecuadamente insuflados. En el segmento superior del lóbulo inferior derecho se identifica un foco nodular en vidrio esmerilado, de ubicación peribronquial de 17 mm, de bordes mal definidos, con un área central de mayor densidad que mide 7 mm. Hacia la periferia se identifica un nódulo sólido subpleural de 8 mm (imagen 157). Pequeños nódulos menores de 3 mm en ambos lóbulos superiores, indeterminados. Nódulo sólido poligonal de 5 mm, basal posterior derecho. Superficies pleurales sin alteraciones. Corazón de tamaño normal. Calcificaciones coronarias. Leve derrame y engrosamiento pericárdico. Grandes vasos mediastínicos de trayecto y calibre normales. Ateromatosis cálcica del arco aórtico, vasos supraaórticos y aorta descendente. No se observan linfonodos mediastínicos aumentados de tamaño. Ganglios hiliares derechos aumentados de tamaño. No se identifican lesiones óseas de aspecto agresivo. Nódulo hipodenso tiroideo derecho.

IMPRESIÓN DIAGNÓSTICA:
Nódulo subsólido peribronquial en el lóbulo inferior derecho, que puede corresponder a una lesión inflamatoria o neoplásica. Adenopatía hiliar derecha. Se recomienda controlar en 6-8 semanas. Leve derrame y engrosamiento pericárdico. Ateromatosis aortocoronaria. Nódulo tiroideo derecho.